TC de tórax

Hallazgos:
Árbol tráqueo-bronquial principal permeable. Grandes vasos mediastínicos de trayecto y calibre normal. Ateromas calcificados en aorta y oclusión de la arteria subclavia izquierda en su origen. Catéter subclavio izquierdo cuyo extremo distal se ubica en aurícula derecha. Pulmones bien insuflados, sin imágenes de condensación. Enfisema paraseptal y centrolobulillar sin cambios. Nódulo descrito en segmento lateral del lóbulo medio no ha presentado cambios. Nódulo en segmento posterior de LSD de 2 mm, sin cambios. No se observa derrame pleural. No se observa linfonodos mediastínicos aumentados de tamaño. Corazón de tamaño normal.

Impresión diagnóstica:
Nódulos pulmonares de naturaleza indeterminada, sin cambios respecto a examen previo de de Marzo 2012. Enfisema pulmonar. Oclusión de la arteria subclavia izquierda en su origen, sin cambios con examen previo.